TC DE TÓRAX
DESCRIPCIÓN DE HALLAZGOS: Examen técnicamente de adecuado, con adecuada opacidad de tronco arterial pulmonar y de ramas. No se observa defectos de llene en arteria pulmonar y sus ramas sugerentes de trombos. Se ha resuelto el trombo del tronco venoso braquiocefálico izquierdo. El calibre vascular se observa conservado. Atelectasias subsegmantarias bibasales y en segmento lingular se mantienen sin cambios respecto a estudio previo. No se identifican focos de condensación, derrame pleural ni pericárdico. Corazón de tamaño normal. Grandes vasos mediastínicos de calibre y trayecto conservado. No se identifican adenopatías mediastínicas. Esqueleto torácico sin evidencia de lesiones de aspecto infiltrativo.
IMPRESIÓN: Sin evidencia de tromboembolismo pulmonar. Resolución del trombo del tronco venoso braquiocefálico izquierdo..